TC DE TÓRAX
HALLAZGOS: Obs abdomen agudo. Hallazgos. Vía aérea principal permeable. No se observa focos de condensación. Bandas pleuroparenquimatosas bilaterales de aspecto residual y cambios postquirúrgicos pulmonares bilaterales. Leve derrame pleural bilateral, a derecha menor que en examen previo y a izquierda ha aparecido derrame con pequeños lóculos y algunas burbujas de gas. Se ha retirado el tubo pleural derecho. Grandes vasos mediastínicos permeables. Imagen hipodensa sugerente de trombo adyacente al catéter yugular izquierdo, este último con extremo distal en la vena subclavia izquierda. Catéter yugular derecho con extremo distal en vena cava superior. Leve dilatación de arterias bronquiales derechas. Corazón de tamaño normal. No se observa derrame pericárdico. No se identifica adenopatías. Sonda enteral avanzada a abdomen. Pequeñas imágenes hipodensas en los cuerpos vertebrales cervicales inferiores y dorsales superiores, inespecíficas y sin cambios. Signos de resección del sexto arco costal posterior izquierdo. Leve enfisema partes blandas toracoabdominal izquierdo.